HALLAZGOS: Árbol traqueo-bronquial principal permeable. Focos de vidrio esmerilado que comprometen LSD, LM y lóbulos inferiores de distribución periférica y algunas peribroncovasculares. Presencia de bandas parenquimatosas en el LID. Atelectasia completa del lóbulo medio secundaria a una lesión nodular en el hilio derecho, con componente endobronquial, que mide 20 mm x 19 mm. Con el contraste tiene densidad de partes blandas de hasta 70UH. Pequeña imagen alargada nodular inespecífica de 6 mm en el LID (im 154). Superficies pleurales y pericardio sin alteraciones. Corazón de tamaño normal. Tronco de la arteria pulmonar mide 26 mm. Grandes vasos mediastínicos de trayecto y calibre normales. Arco aórtico y aorta descendente con placas de ateroma no calcificadas. No se observan linfonodos mediastínicos aumentados de tamaño. Esqueleto torácico sin lesiones de aspecto infiltrativo. Tiroides de tamaño aumentado en relación al lóbulo izquierdo con realce heterogéneo y un nódulo de 33 mm. Columna dorsal con presencia de cambios degenerativos.
IMPRESIÓN DIAGNÓSTICA: Nódulo central hiliar derecho con componente endobronquial en el lóbulo medio y atelectasia obstructiva secundaria. Pequeña imagen nodular alargada en el LID inespecífica. Focos de vidrio esmerilado parcheados de aspecto inflamatorio con patrón concordante con neumonía COVID. Ateromatosis aórtica. Bocio.